TOMOGRAFÍA COMPUTADA DE TÓRAX

HALLAZGOS:
Tráquea y bronquios principales permeables. Tubo endo traqueal a 54 mm de la carina. Persiste la extensión de las condensaciones de ambos lóbulos inferiores, con pequeñas áreas respetadas en segmentos superiores. Densidades centro lobulillares mal definidas en el segmento anterior del LSD. Las áreas de opacidad en vidrio esmerilado en lóbulo medio y lóbulos superiores han evolucionado a condensaciones. No se observan imágenes nodulares mayores de 4 mm. Pleuras y pericardio sin alteraciones. No se observa derrame pleural. Corazón de tamaño normal. Extensa calcificación del anillo valvular aórtico. Grandes vasos mediastínicos de calibre y trayecto conservado. Ateromatosis aorto coronaria. Linfonodos paratraqueales inferiores derechos de hasta 11 mm. Resto de linfonodos mediastínicos e hiliares menores de 10 mm en su eje menor. Esqueleto torácico sin evidencias de lesiones infiltrativas ni traumáticas evidentes. Sonda enteral y catéter venoso central yugular interno derecho, sin cambios de posición. Alambres de cerclaje esternal continuos

IMPRESIÓN:
Hallazgos compatibles con neumonía multifocal, según lo descrito. Resto del estudio sin variaciones significativas.